TC DE TÓRAX
HALLAZGOS: Hemidiafragma izquierdo ascendido, lo que se asocia a cambios quirúrgicos en el pulmón izquierdo. Resto de la vía aérea central permeable. No se observan imágenes de condensación en el parénquima pulmonar. Pequeñas bandas atelectásicas en lóbulo medio y basal derecha y algunas imágenes reticulares en el aspecto posterior del hemitórax derecho posiblemente por hipoventilación. Retracción pleural y algunas bronquiectasias por tracción apicales posteriores izquierdas de aspecto secuelar. Algunos nódulos pulmonares menores de 2 mm sugerentes de impactación mucosa (imagen 61 y 123). Pequeño nódulo de 3 mm. apical izquierdo (imagen 46 ) de morfología levemente poligonal que pudiera corresponder a un linfonodo intrapulmonar. No se observan otros nódulos pulmonares. No se observa derrame pleural. Corazón de tamaño normal. Grandes vasos mediastínicos de calibre conservado, aorta levemente elongada con ateromatosis parcialmente calcificada principalmente en porción descendente. No se observa derrame pericárdico. Pequeño linfonodo paratraqueal derecho de 5 mm. y algunos linfonodos mediastínicos calcificados. No se observan lesiones focales en esqueleto óseo. Esclerosis, quistes subcondrales y leve subluxación anterosuperior de la articulación esternoclavicular derecha. Escaso contenido con densidad líquida de articulación esternoclavicular izquierda. Tiroides aumentada de tamaño, con realce heterogéneo, su lóbulo izquierdo se encuentra parcialmente intratorácico.
IMPRESIÓN DIAGNÓSTICA: Cambios postquirúrgicos pulmonares izquierdos. Cambios de aspecto secuelar pulmonar apical izquierdo. Pequeños nódulos pulmonares de aspecto benignos. Ateromatosis aortica. Los hallazgos descritos en articulación esternoclavicular derecha son sugerentes de osteoartritis de aspecto degenerativa y a izquierda sugieren sinovitis, de estimarse necesario complementar con ecografía.